Tomografía computada de tórax
Hallazgos: Árbol tráqueo-bronquial principal permeable. Grandes vasos mediastínicos de trayecto y calibre normal. Pulmones bien insuflados. Nódulos centrolobulillares en vidrio esmerilado bilaterales de distribución difusa, algunos presentan configuración en árbol en brote, en mayor numero en lóbulo inferior derecho, lóbulo medio y língula. Pequeño foco de condensación en el segmento superior del LII hacia medial y peribronquial en el lóbulo superior derecho. No se observa derrame pleural. Adenopatías mediastínicas e hiliares bilaterales, la mayor en ubicación subcarinal de 12 mm.. Corazón de tamaño normal.
Impresión: Los hallazgos descritos en parénquima pulmonar son compatibles con bronquiolitis infecciosa. Adenopatías hiliares y mediastínicas, más probablemente reactivas.